TC de tórax
Hallazgos: Árbol traqueo bronquial permeable. Cicatriz quirúrgica en el lóbulo superior derecho. Pequeños focos de condensación lobulillar y nodulos centrolobulillares en el segmento basal posterior del LID. Superficies pleurales y pericardio sin alteraciones. Grandes vasos del mediastino de trayecto y calibre conservado. No se observan linfonodos en rango patológico. Distensión del esófago con líquido. Esqueleto torácico sin lesiones traumáticas infiltrativas evidentes.
Impresión: Imágenes compatibles con foco infeccioso en el lóbulo inferior derecho. Lesion cicatricial en el lóbulo superior derecho.